TOMOGRAFÍA COMPUTADA DE TÓRAX

HALLAZGOS:
Árbol tráqueo-bronquial principal permeable. No se observa signos de condensación. Pequeño nódulo de 4 mm en el segmento basal posterior del lóbulo inferior izquierdo (imagen 119). Superficies pleurales y pericardio sin alteraciones. Grandes vasos mediastínicos de calibre y trayecto normal. Corazón de tamaño normal Adenopatías hiliares izquierdas, miden 10 mm en su diámetro mayor, paratraqueales y subcarinales. No se observan otros linfonodos aumentados de tamaño. No se observa lesiones óseas traumáticas ni destructivas.

IMPRESIÓN DIAGNÓSTICA:
Nódulo pulmonar basal izquierdo, de aspecto indeterminado. Adenopatías hiliares y mediastínicas izquierdas inespecíficas.